Informe de TC de tórax
Descripción de hallazgos: Examen técnicamente adecuado, con buena opacificación de la arteria pulmonar y sus ramas. No se observan defectos de llene en el árbol arterial pulmonar compatibles con trombos. Tronco de la arteria pulmonar de 29 mm de diámetro. Cámaras cardíacas de tamaño conservado, con relación VD/VI < 1. Grandes vasos mediastínicos sin alteraciones. Ateromatosis aórtica y de arterias coronarias. No se observan linfonodos mediastínicos aumentados de tamaño. Adenopatías hiliares derechas de hasta 15 mm. Linfonodos hiliares izquierdos menores a 10 mm. Superficies pleurales y pericardio sin alteraciones. Árbol traqueo-bronquial principal permeable. Engrosamiento parietal difuso de la vía aérea. Secreciones en bronquio fuente derecho. Fenómenos de impactación mucosa en vía aérea periférica. Foco de condensación periférico , mal delimitado, en el segmento posterior del LSD, con realce heterogéneo y áreas hipodensas de hasta 27 mm en su espesor. Extenso enfisema centrolobulillar y paraseptal, de predominio hacia lóbulos superiores. Bandas parenquimatosas densas en lóbulo inferior derecho y língula. Esqueleto torácico sin lesiones traumáticas ni infiltrativas evidentes. En cortes de abdomen superior se observa un nódulo suprarrenal izquierdo de 23 mm y 18 UH y un posible quiste renal izquierdo
Impresión diagnóstica: Examen sin evidencias de tromboembolismo pulmonar. Foco de condensación en el lóbulo superior derecho con áreas de aspecto necrótico asociado a adenopatías hiliares ipsilaterales que pueden ser de origen infeccioso o neoplásico. Extenso enfisema pulmonar. Ateromatosis aórtica y de arterias coronarias. Nódulo suprarrenal izquierdo, de naturaleza indeterminada en este estudio. Posible quiste renal izquierdo.